INFORME DE TC DE TÓRAX
ANTECEDENTES CLÍNICOS: Tromboembolismo pulmonar hace 1 año.
DESCRIPCIÓN DE HALLAZGOS: En el territorio vascular pulmonar se observan tenues defectos de llene en arteria segmentaria en el lóbulo inferior derecho y otro defecto en arteria segmentaria posterior del lóbulo inferior izquierdo. El resto del territorio vascular pulmonar es se observa un de calibre conservado y permeable. Aorta tronco de la arteria pulmonar de calibre normal, mide 23 mm. Corazón de tamaño normal. La relación VD - VI es menor de 1. No se Obs aorta torácica trayecto y calibre conservado. No se observan adenopatías hiliares o mediastínicas. Tráquea y bronquios permeables. En el parénquima pulmonar no se observan focos de condensación ni nódulos sospechosos. Bandas atelectásicas subsegmentarias bilaterales. .
IMPRESIÓN: Pequeños trombos lienales segmentarios en lóbulos inferiores, de aspecto crónico.